Informe de TC de tórax

Hallazgos:
Tráquea, vía aérea central permeables, sin lesiones endoluminales. No se observa bronquiectasias. Derrame pleural bilateral de leve cuantía. No observo adenopatías mediastínicas. Calcificaciones abundante en la aorta y las arterias coronarias. Vía venosa central derecha con extremo distal en vena cava superior. No observo derrame pericárdico ni engrosamiento. Finas opacidades atelectásicas en ambos lóbulos inferiores y lóbulo superior izquierdo. Cambios degenerativos en la columna dorsal.

Impresión:
Sin evidencias de lesiones atribuibles a vasculitis en el parénquima pulmonar. Leve derrame bilateral. Ateromatosis aorto coronaria.